Informe de TC de tórax

Descripción de hallazgos:
Arbol traqueo-bronquial principal permeables. Pulmones sin imágenes de condensación. No se observa nódulos mayores de 4 mm. Superficies pleurales y pericárdicas sin alteraciones. Corazón de tamaño normal. Grandes vasos mediastínicos de trayecto y calibre normales. Pequeño vaso mediastínico subaórtico, que impresiona corresponder a ductus arterioso permeable, que mide 2 mm de diámetro. No se observa linfonodos mediastínicos aumentados de tamaño. Esqueleto torácico sin lesiones de aspecto agresivo. Reservorio en pared torácica anterior izquierda con catéter con extremo insinuado en vena cava superior.

Impresión diagnóstica:
Estudio sin evidencias de diseminación para Ca de colon operado. Posible ductus arterioso persistente.